Hallazgos:
Se logra adecuado contraste a nivel de arteria pulmonar y ramas segmentarias. No se observan defectos de llene sugerentes de trombos. Tronco arteria pulmonar de calibre normal, mide 28 mm a nivel de la bifurcación. Cámaras cardiacas de tamaño normal, sin desviación de septo y con relación VD/VI menor a 1. Grandes vasos mediastínicos de calibre normal. Ateromatosis aórtica y de los troncos supraaórticos. Árbol tráqueo-bronquial principal permeable. Extensas opacidades en vidrio esmerilado bilaterales de predominio periférico y basal, asociado a focos de condensación periféricos en ambas bases y atelectasias subsegmentarias en ambos lóbulos inferiores. Superficies pleurales y pericardio sin alteraciones. No se observa derrame pleural. No se observan linfonodos mediastínicos aumentados de tamaño.

Impresión:
Examen sin evidencias de tromboembolismo pulmonar. Hallazgos altamente sugerentes de neumonía multifocal por COVID-19.